Tomografía computada de tórax
Hallazgos: Examen con importante artefacto de movimiento, en estas condiciones: Árbol traqueo-bronquial principal permeable. Pulmones poco insuflados. Focos de condensación en el segmento posterior del lóbulo superior y segmentos basales del lóbulo inferior derecho. Atelectasias subsegmentarias en banda en ambos lóbulos inferiores y en la língula. No se observan nódulos sospechosos. Derrame pleural laminar bilateral, no se observa neumotórax. Cardiomegalia global, asociada a derrame pericárdico, de mayor cuantía que estudio previo. Calcificaciones coronarias. El tronco de la arteria pulmonar se encuentra aumentado de calibre, mide 41 mm. Ateromatosis calcificada del arco aórtico, vasos supraaórticos y aorta descendente. Marcapasos implantado en la pared torácica superior izquierda, con extremo distal de electrodo en ventrículo derecho. No se observan adenopatías mediastínicas. Cambios degenerativos de columna dorsolumbar.
Impresión: Focos de condensación en lóbulo superior e inferior derechos. Leve derrame pleural bilateral. Cardiomegalia global. Derrame pericárdico. Dilatación del tronco de la arteria pulmonar. Ateromatosis aórtica, coronaria y de los vasos supraaórticos.